TC de tórax

Hallazgos:
Árbol traqueo bronquial principal permeable. Sin imágenes de condensación. Pequeño nódulo de 3 mm en el segmento posterior del LSI (imagen 150, serie 1). Algunas atelectasias en segmentos basales a derecha. Superficies pleural y pericárdica sin alteraciones. No se observa derrame pleural ni neumotórax. Corazón de tamaño normal. El tronco de la arteria pulmonar mide 30 mm, sin cambios. El resto de los grandes vasos mediastínicos son de calibre y trayecto normales. Ateromatosis aórtica calcificada y de troncos supraaórticos. No observo linfonodos mediastínicos aumentados de tamaño. Adenopatías paracardiacas derechas de hasta 8 mm, de leve mayor tamaño que en estudio previo. Esqueleto torácico sin lesiones infiltrativas evidentes. Cambios degenerativos cervicales y dorsales multisegmentarios y acuñamiento anterior de cuerpos vertebrales cervicales inferiores y de T9, éste último sin cambios.

Impresión diagnóstica:
Leve dilatación del tronco de la arteria pulmonar, sin cambios. Ateromatosis aórtica y de troncos supra-aórticos.